TC de tórax
Descripción de hallazgos: Examen técnicamente adecuado, con buena opacificación de la arteria pulmonar y sus ramas. No se observan defectos de llene en el árbol arterial pulmonar compatibles con trombos. Tronco de la arteria pulmonar se encuentra dilatado, mide de 36 mm de diámetro. Cardiomegalia a expensas de cámaras derechas, con relación VD/VI >1, sin cambios. No se observa derrame pericárdico. Dilatación y ateromatosis aortica sin variaciones. Restantes vasos mediastínicos sin alteraciones. Catéter subclavio derecho, con extremo distal en vena cava superior. No se observan linfonodos mediastínicos aumentados de tamaño. Moderado derrame pleural bilateral, no presente en examen previo, con atelectasias pasivas secundarias. Árbol traqueo-bronquial principal permeable, con secreciones en tráquea y ambos bronquios fuentes. Extenso enfisema centrobulillar y paraseptal. Ha aparecido vidrio esmerilado difuso de predominio en LSI, asociado a focos de condensación multisegmentarios bilaterales, el de mayor tamaño en segmento apicoposterior del LSI. Nódulo sólido pulmonar de 11 mm en el segmento basal lateral derecho. Esqueleto torácico sin lesiones óseas traumáticas ni destructivas evidentes..
Impresión: Examen sin evidencias de tromboembolismo pulmonar actual. Focos de condensación multisegmentarios y vidrio esmerilado difuso de predominio en LSI, que pueden tener un origen inflamatorio-infeccioso. Moderado derrame pleural bilateral, de reciente aparición, con atelectasias pasivas secundarias. Nódulo sólido pulmonar basal derecho, de naturaleza indeterminada. Resto del examen sin cambios significativos.